Descripción de hallazgos: Examen técnicamente adecuado, con buena opacificación de la arteria pulmonar y sus ramas. No se observan defectos de llene en el árbol arterial pulmonar compatibles con trombos. Tronco de la arteria pulmonar de 29 mm de diámetro. Corazón de tamaño aumentado, la aurícula izquierda mide 65 mm y la derecha hasta 64 mm. Normal relación VD/VI. Árbol traqueo-bronquial principal permeable,. Atelectasias bibasales y bandas atelectasicas subsegmentarias. No hay focos de condensación ni neumotórax. Derrame pleural bilateral, de menor cuantía que en examen previo. Grandes vasos mediastínicos de trayecto y calibre normales. Adenopatías subcarinales sin cambios significativos. Ha disminuido los cambios de atenuación cervicales izquierdos y mediastínicos anteriores, también ha desaparecido el gas. Esqueleto torácico sin lesiones.
Impresión: Examen sin evidencias de tromboembolismo pulmonar. Cardiomegalia. Derrame pleural bilateral de menor cuantía que en examen anterior.